TC de tórax
Antecedentes clínicos: Lesión de aspecto proliferativo en colon sigmoides.
Hallazgos: Vía aérea central permeable. Estructuras vasculares mediastínicas de trayecto y calibre normales. No se observa linfonodos mediastínicos aumentados de tamaño. Corazón de tamaño normal. Pericardio fino. Nódulo de esmerilado de 5 m de diámetro en segmento apicoposterior de lóbulo superior izquierdo (imagen 58). Dos pequeños focos de atenuación en vidrio esmerilado en el LID, el mayor de 30 mm de diámetro en el segmento superior de este lóbulo. Superficie pleural lisa.
Impresión: Sin signos sugerentes de diseminación intratorácica. Nódulo en vidrio esmerilado del lóbulo superior izquierdo de naturaleza determinada. Se sugiere controlar. Peqiueños focos de atenuación en vidrio esmerilado en el lóbulo inferior derecho inespecíficos, posiblemente de origen inflamatorio.